Informe de TC de tórax
Hallazgos: Árbol traqueo- bronquial principal permeable. Pulmones sin imágenes de condensación ni nódulos sospechosos. Nódulo calcificado de 3 mm en el lóbulo medio, benigno. Superficies pleurales y pericardio sin alteraciones. Corazón de tamaño normal. Grandes vasos mediastínicos de trayecto y calibre normales. Reservorio quimioterapia la región pectoral derecha con extremo distal en vena cava superior. No se observan linfonodos mediastínicos, hiliares ni axilares de tamaño aumentado. Esqueleto torácico sin lesiones traumáticas ni destructivas.
Impresión diagnóstica: Examen sin evidencias de diseminación torácica.